Informe de TC de tórax
Hallazgos: Tráquea y bronquios principales permeables. Engrosamiento difuso de las paredes bronquiales. No se observa condensaciones. Nódulo en vidrio esmerilado de 10 mm en el segmento apical del lóbulo superior izquierdo (imagen 52). Otras opacidades nodulares en vidrio esmerilado mal definidas de hasta 5 mm periféricas en los lóbulos superiores, con aspecto de bronquiolitis respiratoria en relación con hábito tabáquico. Enfisema pulmonar de predominio paraseptal leve. Superficies pleurales conservadas, sin derrame. No se aprecia linfonodos mediastínicos mayores de 10 mm. Corazón de tamaño normal. Las arterias coronarias presentan dos stents en el territorio de la descendente anterior y dos en el territorio de la arteria circunfleja. Mínimo derrame pericárdico. Origen de la arteria carótida común izquierda en el tronco arterial braquiocefálico derecho, como variante anatómica. No se visualiza las venas yugulares internas y la vena innominada es pequeña, posiblemente secuelas de trombosis. Enfermedad ateromatosa de la aorta con placas parcialmente calcificadas en la porción descendente intratorácica, algunas de superficie irregular. Catéter venoso central de hemodiálisis con extremo distal en aurícula derecha. Esqueleto torácico sin lesiones infiltrativas. Aumento difuso de tamaño de la glándula tiroides.
Impresión diagnóstica: Nódulo pulmonar en vidrio esmerilado en el lóbulo superior izquierdo, de naturaleza indeterminada. Se sugiere controlar en 6 a 12 meses. Enfisema pulmonar leve. Ateromatosis aortocoronaria. Bocio.